Hallazgos: Árbol traqueo bronquial principal permeable. No se observa focos de condensación. Imágenes aisladas de enfisema pulmonar. También se observa algunos nódulos pulmonares calcificados de aspecto benigno. Calcificaciones parietales aórticas. Gruesas calcificaciones en las comisuras de la válvula aórtica. Aorta ascendente discretamente dilatada, mide aproximadamente 3.9 cm en el tercio medio. Electrodos marcapasos en aurícula derecha y ventrículo derecho. Cámaras cardíacas de tamaño dentro de rangos normales.